Informe de TC de tórax

Antecedentes:
Neoplasia pulmonar. Control. Se compara con tomografía de junio de 1017.

Descripción de hallazgos:
Tráquea y bronquios principales permeables Persiste la lesión atelectásica residual en el lóbulo superior izquierdo, sin cambios de morfología o tamaño. No se observan focos de condensación. Pequeños nódulos pulmonares derechos sin cambios. No han aparecido otros nódulos. No se observa derrame pleural. Corazón y grandes vasos sin cambios. Leve cantidad de líquido pericárdico. Vía venosa en vena cava superior. No se observan adenopatías hiliares o mediastínicas. Estructura ósea sin lesiones.

Impresión:
Lesión residual paramediastínica izquierda sin cambios. Pequeño nódulo pulmonar derecho sin variaciones.